TC de tórax

Hallazgos:
Árbol tráqueo-bronquial principal permeable. Grandes vasos mediastínicos de trayecto y calibre normal. Pulmones bien insuflados, sin sombras de condensación ni nódulos. No se observa linfonodos mediastínicos aumentados de tamaño. Corazón de tamaño normal. Fractura del arco anterior de la novena costilla izquierda. No se observa neumotórax. No se observa derrame pleural.

Impresión diagnóstica:
Fractura del arco anterior de la novena costilla izquierda.